Hallazgos: Arbol tráqueo bronquial principal permeable. No se observan imágenes de condensación. Presencia de bandas atelectásicas subsegmentarias bibasales. Los nódulos presentes en el segmento medial del lóbulo medio, segmento basal posterior y basal lateral del lóbulo inferior derecho no presentan cambios en su tamaño respecto a examen previo. Nódulos subpleurales bilaterales, todos ellos menores a 10 mm, sin cambios respecto a examen previo. Quiste pulmonar paracisural derecho. Superficies pleurales y pericardio sin alteraciones. Corazón de tamaño normal. Grandes vasos mediastínicos de calibre conservado. El tronco de la arteria pulmonar mide 26 mm. La raíz de la aorta mide 38 mm. No se observan linfonodos mediastínicos aumentados de tamaño.
Impresión: Control nódulos pulmonares sin cambios respecto a examen previo.